Tomografía computada de tórax
Hallazgos: Se ha instalado un tubo de drenaje pleural en la base izquierda que se observa ubicado hacia la región posterior. Ha disminuido significativamente el derrame pleural visible que se visualizaba en estudio anterior. La densidad del derrame residual es de 2 UH (líquido). No se observan imágenes de hematoma o hemotórax. Leve condensación subpleural basal posterior izquierda. En el pulmón derecho se observan opacidades en vidrio esmerilado y de relleno alveolar en lóbulo inferior y lóbulo superior derecho, escasamente también en el lóbulo medio, las cuales pudieran corresponder a una enfermedad infecciosa. Tráquea y bronquios permeables. Grandes vasos de configuración y calibre conservado. Ateromatosis aórtica y de arterias coronarias. No se observa linfonodos hiliares o mediastínicos aumentados de tamaño. Ginecomastia.
Impresión diagnóstica: Disminución significativa del derrame pleural izquierdo en relación a la instalación de un tubo de drenaje pleural. Opacidades en vidrio esmerilado y de condensación en el pulmón derecho que pueden corresponder a un compromiso infeccioso.